Tomografía computada de tórax

Hallazgos:
Tráquea y bronquios permeables. Parénquima pulmonar sin focos de condensación ni nódulos sospechosos. No se observa derrame pleural. Aorta torácica y arteria pulmonar de calibre conservado. Corazón de tamaño normal. No se observan adenopatías hiliares o mediastínicas. Vía venosa con extremo en aurícula derecha. Estructura ósea sin lesiones destructivas o infiltrativas. Lesiones lipomatosas subcutáneas sin cambios.

Impresión diagnóstica:
Examen sin hallazgos sugerentes de diseminación en el tórax